Informe de TC de tórax

Descripción de hallazgos:
Tráquea y bronquios fuentes permeables. No se observa focos de condensación. Nódulo sólido de bordes espiculados del lóbulo superior izquierdo, mide aproximadamente 17 mm y no muestra variaciones significativas de tamaño. Masa peribroncovascular en segmento anterior de lóbulo superior derecho, asociado a fenómenos de retracción y con algunos contornos espiculados, sin cambios significativos de tamaño. Tampoco hay variaciones significativas en número ni tamaño de los pequeños nódulos pulmonares bilaterales de predominio subpleural. No se observa derrame pleural. Grandes vasos mediastínicos de calibre y trayecto conservados. Corazón de tamaño normal. No se observa linfonodos mediastínicos aumentados de tamaño. Nódulos tiroideos hipodensos bilaterales. Lesiones escleróticas en el esqueleto torácico sin cambios. Calcificación mamaria derecha de 2 mm.

Impresión:
Masas pulmonares bilaterales sin variaciones de tamaño. Pequeños nódulos pulmonares bilaterales estables en tamaño. Resto del estudio sin cambios significativos.